Tomografía computada de tórax

Hallazgos:
Vía aérea principal permeable. Ha disminuido de tamaño el nódulo pulmonar descrito previamente, en el lóbulo inferior derecho (img. 97) de 4 a 2 mm. Dos pequeños nódulos de 4 y 3 mm en relación con cisuras en imágenes 70 y 93. Corazón de tamaño normal. Superficies pleurales y pericárdicas sin alteraciones. Grandes vasos mediastínicos de calibre y trayecto normales. El tronco de la arteria pulmonar mide 25 mm, y la aorta ascendente mide 32 mm. Pequeño linfonodo retrocrural de 5 mm derecho (antes media 6 mm.) Linfonodo hiliar derecho de 7 mm. sin cambios. Esqueleto torácico sin alteraciones destructivas. Catéter de QMT con su extremo distal en vena cava superior.

Impresión:
Leve disminución de tamaño de nódulo. Disminución de tamaño de linfonodo retrocrural.